Informe de TC de tórax

Hallazgos:
Examen técnicamente adecuado, con buena opacificación de la arteria pulmonar y sus ramas. No se observan defectos de llene en el árbol arterial pulmonar compatibles con trombos. Tronco de la arteria pulmonar de 22 mm de diámetro. Leve cardiomegalia global. Aorta torácica de calibre normal, permeable, con placas parietales. Linfonodo paratraqueal superior izquierdo aumentado de tamaño, mide 12 mm Árbol traqueo-bronquial principal permeable. Pulmones adecuadamente insuflados, sin imágenes de condensación Bandas atelectásica en ambas bases y áreas de aspecto cicatricial. No se observa derrame pleural ni neumotórax. Tiroides heterogénea con una imagen nodular en el istmo.

Impresión:
Examen sin evidencias de tromboembolismo pulmonar. Leve cardiomegalia global. Linfonodo paratraqueal superior izquierdo aumentado de tamaño Ateromatosis aórtica. Imagen nodular en el istmo tiroideo. Si se estima necesario estudiar con ecografía.